Informe de TC de tórax
Descripción de hallazgos: Árbol traqueo-bronquial principal permeable. No se observan focos de condensación ni opacidades en vidrio esmerilado que sugieran contusión. Finas bandas atelectásicas subsegmentarias bibasales y opacidad en banda lingular inferior, de aspecto atelectásico. Pequeñas opacidades nodulares subpleurales en el segmento basal posterior del lóbulo inferior izquierdo. No se observa derrame pleural ni neumotórax. Grandes vasos mediastínicos de trayecto y calibre habituales. No se observan linfonodos mediastínicos mayores a 10 mm. Corazón de tamaño normal. No se observa derrame pericárdico. Fracturas no desplazadas de los segmentos anteriores del segundo y tercer arcos costales izquierdos. Aumento de volumen y aumento de la atenuación del tejido adiposo prepectoral derecho. En las porciones visibles del abdomen se identifican divertículos de colon ascendente, transverso y descendente, no complicados.
Impresión: Fracturas no desplazadas del tercer y cuarto arcos costales izquierdos. Aumento de volumen y de la atenuación del tejido adiposo prepectoral derecho. Pequeñas opacidades nodulares subpleurales basales izquierdas, inespecíficas. Divertículos de colon, no complicados.